TOMOGRAFÍA COMPUTADA DE TÓRAX
DESCRIPCIÓN DE HALLAZGOS: Tráquea y bronquios permeables, de calibre normal. No se observan focos de condensación ni nódulos sospechosos. Ascenso del hemidiafragma derecho asociado a atelectásica pasiva en el lóbulo inferior y del lóbulo medio. Superficies pleurales normales. Grandes vasos mediastínicos y corazón sin cambios. Ateroesclerosis aórtica y coronaria. No se observan adenopatías hiliares o mediastínicas. Hernia hiatal por deslizamiento. Nódulos tiroideos derechos, uno de ellos de menor tamaño que en el estudio anterior.
IMPRESIÓN: Examen sin hallazgos sugerentes de diseminación de su enfermedad en el tórax. Resto del estudio sin cambios significativos.